Descripción de hallazgos:
Se logra adecuado contraste a nivel de arteria pulmonar y ramas segmentarias. No se observan defectos de llene sugerentes de trombos. Arteria pulmonar a nivel de la bifurcación de calibre normal, mide 21 mm. Cámaras cardiacas de tamaño normal, con relación VD/VI menor a 1. Árbol tráqueo-bronquial principal permeable. Grandes vasos mediastínicos de trayecto y calibre normal. Pulmones bien insuflados, sin imágenes categóricas de condensación. Múltiples opacidades nodulares bilaterales, mal definidas, en vidrio esmerilado, más visibles en lóbulo superior de inferior izquierdo. Opacidad irregular basal posterior del lóbulo inferior derecho, de aspecto residual. No se observa derrame pleural. No se observan linfonodos mediastínicos aumentados de tamaño. Quiste cortical de aspecto simple renal derecho.

Impresión:
Examen negativo para tromboembolismo pulmonar. Múltiples opacidades nodulares en vidrio esmerilado, que pudiesen estar en contexto inflamatorio - Infeccioso. Opacidad irregular basal posterior del lóbulo inferior derecho, de aspecto residual.